TOMOGRAFÍA COMPUTADA DE TÓRAX

HALLAZGOS:
Pequeño traqueocele. Enfisema paraseptal y centro acinar distribuidos fundamentalmente en los lóbulos superiores. Finas densidades lineales de aspecto residual en los lóbulos inferiores. Grandes vasos de trayecto y calibre normal. Corazón de tamaño normal. Pericardio sin alteraciones. Linfonodos hiliares y mediastínicos normales.

IMPRESIÓN:
Enfisema pulmonar.